Informe de TC de tórax
Hallazgos: Árbol traqueo-bronquial principal permeable. Cambios postquirúrgicos de lobectomía del LID, con leve engrosamiento pleural basal, sin cambios significativos respecto a estudios previos. Los en vidrio esmerilado de los focos del mismo lado agrupadas asociados la tercera nódulos de 1 Hz lado cuadrado. Los focos en vidrio esmerilado agrupados asociados a micronódulos en configuración en árbol en brote en el segmento lateral del lóbulo medio han presentado un comportamiento diverso, algunos permanecen estables, otros se han resuelto, y se ha agregado una opacidad subpleural nueva que mide 9 mm. Los focos de opacidad en vidrio esmerilado del segmento posterior del lóbulo superior derecho, presentan un leve aumento de tamaño y densidad respecto al estudio previo. Persiste sin cambios nódulo en vidrio esmerilado de 4 mm ubicado en el segmento basal posterior del lóbulo inferior izquierdo (imagen 200). Pericardio sin alteraciones. Corazón de tamaño normal. Ateromatosis cálcica coronaria. Grandes vasos mediastínicos de trayecto y calibre normales. Linfonodo prevascular de 11 mm, parcialmente calcificado, sin cambios respecto a estudio previo. No se observan otros linfonodos mediastínicos aumentados de tamaño. Cambios degenerativos de la columna dorsal. Persiste foco esclerótico en el aspecto lateral de la 7ma costilla derecha, inespecífico, sin cambios. No se observan otras lesiones óseas infiltrativas.
Impresión diagnóstica: Opacidades agrupadas de aspecto inflamatorio en el lóbulo medio, que han tenido un comportamiento diverso. Aumento de la densidad de la opacidad focal en vidrio esmerilado del lóbulo inferior derecho, de naturaleza indeterminada, eventualmente caracterizar con PET. Nódulo pulmonar en vidrio esmerilado izquierdo, sin cambios. Ateromatosis coronaria.